TOMOGRAFÍA COMPUTADA DE TÓRAX

DESCRIPCIÓN DE HALLAZGOS:
Artefacto de movimiento respiratorio y cardiaco, que degradan la calidad del estudio. Adecuado contraste de la arteria pulmonar y sus ramas principales, sin identificarse defectos de llene sugerentes de trombos. Tronco de la arteria pulmonar de calibre normal. Cámaras cardiacas de tamaño conservado, con una relación VD-VI menor de 1. Linfonodos mediastínicos de tamaño normal. No se observa derrame pleural. Vía aérea principal permeable. No se observa focos de condensación ni nódulos pulmonares sospechosos. Esqueleto torácico sin lesiones destructivas.

IMPRESIÓN DIAGNÓSTICA:
Examen sin evidencias de tromboembolismo pulmonar.